INFORME DE TC DE TÓRAX

HALLAZGOS:
Se logra adecuado contraste a nivel de arteria pulmonar y ramas segmentarias. No se observan defectos de llene sugerentes de trombos. Arteria pulmonar a nivel de la bifurcación de calibre normal, mide 26 mm. Cámaras cardiacas de tamaño normal, sin desviación de septo y con relación VD/VI menor a 1. Árbol tráqueo-bronquial principal permeable. Grandes vasos mediastínicos de trayecto y calibre normal. Con placas de ateromas calcificadas aorticas y en arterias coronarias. Pulmón izquierdo disminuido de volumen respecto al contralateral. , sin imágenes de condensación. Bandas atelectásicas subsegmentarias basales izquierdas. Engrosamiento pleural apical bilateral, mayor a izquierda, con placas calcificadas pleurales izquierdas. No se observa derrame pleural. No se observa linfonodos mediastínicos aumentados de tamaño.

IMPRESIÓN:
Examen negativo para tromboembolismo pulmonar. Engrosamiento pleural apical bilateral, mayor a izquierda, y calcificaciones pleurales izquierdas. Considerar enfermedad relacionada al asbesto o lesiones de aspecto secuelar. Ateromatosis aortica y coronaria.